Hallazgos:
Árbol tráqueo-bronquial principal permeable. Las opacidades reticulares bilaterales asociadas a áreas de panalización y bronquiectasias más bronquiolectasias por tracción no han variado significativamente en extensión. Resolución casi completa de las áreas de vidrio esmerilado bilaterales. No se observa focos de condensación. El nódulo de 6 mm del segmento apical del lóbulo superior derecho persiste sin cambios (imagen 46). No se observa otros nódulos mayores a 4 mm. No se observa derrame pleural ni neumotórax. Corazón de tamaño normal. No se observa derrame pericárdico. Aumento de calibre del tronco de la arteria pulmonar hasta 32 mm. No se observa linfonodos mediastínicos ni hiliares aumentados de tamaño. Hernia hiatal por deslizamiento, sin cambios. No se observa lesiones traumáticas ni destructivas en el esqueleto torácico. No hay cambios en las calcificaciones retroperitoneales descritas previamente.

Impresión:
Control de enfermedad pulmonar difusa con patrón consistente con UIP, sin cambios significativos respecto a estudio previo. Disminución significativa del componente en vidrio esmerilado parcheado bibasal. Resto del estudio sin cambios significativos.